Hallazgos: Vía aérea principal permeable. Engrosamiento difuso de las paredes bronquiales y algunas secreciones en la tráquea y bronquio fuente derecho. Hiperinsuflación pulmonar, con estabilidad enfisema que impresiona panacinar. No se identifica imágenes de condensación y nódulos de carácter sospechoso.. Granulomas calcificados bilaterales de hasta 3 mm, benignos. Superficies pleurales y pericardio sin alteraciones. Corazón de tamaño normal. Calcificaciones de la válvula aórtica, sin cambios. Grandes vasos mediastínicos de calibre normal. Ateromatosis parcialmente calcificada del origen de los troncos supraaórticos y de la aorta descendente. No se identifica linfonodos mediastínicos aumentado de tamaño. Esqueleto torácico sin lesiones óseas traumáticas ni destructivas evidente. Lesión hipodensa hepática izquierda, posiblemente quiste, sin variaciones.
Impresión: Enfisema pulmonar panacinar, estable. Ateromatosis aórtica.